Descripción de hallazgos: Árbol tráqueo bronquial principal permeable. Pulmones adecuadamente insuflados, no se observan imágenes de condensación ni nódulos. Superficies pleurales y pericardio sin alteraciones. Corazón de tamaño normal. Grandes vasos mediastínicos de trayecto y calibre normal. Ateromatosis cálcica de algunas ramas supraaórticas. Catéter venoso central izquierdo con su extremo distal en la vena cava superior. No se observan linfonodos mediastínicos aumentados de tamaño. Esqueleto torácico sin lesiones óseas traumáticas ni destructivas.
Impresión: Examen sin evidencias de diseminación intratorácica de su primario conocido.